Informe de TC de tórax

Hallazgos:
Vía aérea principal permeable. Se observa progresión del extenso compromiso parenquimatoso pulmonar caracterizado por aumento del retículo subpleural asociado a bronquiectasias y bronquiolectasias por tracción, con algunas áreas de panal de distribución parchada, sin una evidente distribución ápico-basal, y con algunas opacidades en vidrio esmerilado de predominio basal. Superficies pleurales y pericardio sin alteraciones. Corazón de tamaño normal. Ateromatosis calcificada aórtica y coronarias. Grandes vasos mediastínicos de trayecto y calibre normales. Adenopatías paratraqueales, prevasculares y subcarinales no confluentes de hasta 16 mm. Esqueleto torácico sin lesiones traumáticas ni infiltrativas evidentes. Cambios degenerativos disco vertebrales multisegmentarios.

Impresión diagnóstica:
Progresión significativa de la enfermedad pulmonar difusa fibrosante, actualmente con patrón de UIP. Ateromatosis calcificada aórtocoronaria.